TC de tórax

Descripción de hallazgos:
Se obtuvo buena opacificación del tronco y las ramas de la arteria pulmonar. No se observan defectos de llenado sugerentes de trombos. Calibre del tronco de la arteria pulmonar alcanza 32 mm. La relación entre el diámetro del ventrículo derecho y el ventrículo izquierdo es menor a 1. No se observa derrame pericárdico ni derrame pleural. Árbol tráqueo-bronquial principal permeable. Bandas atelectásicas bibasales. No se observa linfonodos mediastínicos aumentados de tamaño. Corazón de tamaño levemente aumentado.

Impresión:
Examen negativo para TEP. Dilatación del tronco de la arteria pulmonar, lo que puede traducir hipertensión pulmonar. Leve Cardiomegalia.